Informe de TC de tórax

Hallazgos:
Tubo endotraqueal con extremo distal a 25 mm sobre carina. Sonda enteral en lumen esofágico. Vía venosa que ingresa por vena yugular derecha y cuyo extremo distal se encuentra en vena cava superior. Árbol tráqueo-bronquial principal permeable. Grandes vasos mediastínicos de trayecto y calibre normal. Ateromatosis calcica aórtica. Pulmones bien insuflados. Han aparecido focos de condensación bilateral multilobular que compromete principalmente segmentos posteriores, asociado a densidad difusa en vidrio esmerilado bilateral que ha aumentado con respecto a examen previo. Múltiples imágenes de enfisema centrolobulillar y paraseptal de predominio apical y bilateral. Panalización de predominio derecho posterior, sin variación significativa respecto a examen previo. Linfonodos mediastínicos aumentados de tamaño hiliar derecha y aortopulmonares de hasta 12 mm. Corazón de tamaño normal.

Impresión diagnóstica:
Focos de condensación bilaterales sugerentes de neumonía multifocal . Enfisema pulmonar bilateral asociado a áreas de fibrosis pulmonar. Adenopatías mediastínicas.